Tomografía computada de tórax
Descripción de hallazgos: Árbol tráqueo-bronquial principal permeable. Grandes vasos mediastínicos de trayecto y calibre normal. Pequeña placa ateromatosa calcificada en el arco aoritico. Pulmones bien insuflados, sin sombras de condensación. Nodulo calcificado de 3 mm de diámetro en el segmento apical del lobulo superior derecho. Nodulo calcificado de 3 mm de diámetro en el segmento medial del lobulo medio. Nodulo de 3 mm de diámetro en el segmento apicoposterior del lobulo superior izquierdo. No se observa derrame pleural. No se observa linfonodos mediastínicos aumentados de tamaño. Corazón de tamaño normal.
Impresión: Nodulos pulmonares calcificado de aspecto benigno. Nodulo pulmonar de naturaleza indeterminada.